Informe de TC de tórax
Hallazgos: Árbol traqueo-bronquial principal permeable. Dilatación difusa de la tráquea y en menor medida de bronquios principales, con divertículos traqueales de hasta 32 mm. Engrosamiento bronquial y bronquiectasias difusas de tipo cilíndrico, varicosas y quísticas, algunas de ellas con calcificaciones, de aspecto secuelar, con fenómenos retráctiles en los lóbulos superiores, lóbulo medio y língula, mayor a derecha, desviando la tráquea hacia este lado. Disminución de volumen de los lóbulos superiores, lóbulo medio y língula, con hiperinsuflación compensatoria de lóbulos inferiores. Opacidades en vidrio esmerilado y patrón en mosaico, más evidente en lóbulos inferiores, con disminución relativa de los vasos en las áreas hipodensas y aumento de calibre de los vasos pulmonares centrales. Engrosamiento de septos interlobulillares, bibasal mayor a derecha. Imágenes cistoideas de pared fina en ambos lóbulos inferiores, algunos subpleurales de hasta 32 mm, con aspecto de enfisema. Tenue enfisema centrolobulillar. No se observa imágenes de condensación ni nódulos mayores de 4 mm. Superficies pleurales y pericardio sin alteraciones. No se observa derrame pleural. Corazón de tamaño normal. Grandes vasos mediastínicos de trayecto normal. El tronco de la arteria pulmonar mide 25 mm, sin embargo sus ramas son de calibre aumentado (la arteria pulmonar derecha mide 29 mm). No se observa adenopatías mediastínicas ni hiliares. Esqueleto torácico sin lesiones traumáticas ni infiltrativas evidentes. Pectus excavatum y escoliosis dorsal levoconvexa. Dilatación esofágica.
Impresión: Traqueobroncomegalia y divertículos traqueales, hallazgos sugerentes de síndrome de Mounier-Kuhn tipo 2, posiblemente adquirido. Bronquiectasias y fenómenos cicatriciales en lóbulos superiores, LM y língula, según lo descrito, de aspecto secuelar. Mosaico de perfusión, compatible con bronquiolitis constrictiva. Diltatación de las ramas de la arteria pulmonar. Puede estar en contexto de hipertensión arterial pulmonar. Pectus excavatum y escoliosis dorsal levoconvexa. Dilatación esofágica de aspecto secuelar.